Antecedentes clínicos:
Observación tromboembolismo pulmonar.

Hallazgos:
Adecuada opacificación de la arteria pulmonar y sus ramas principales, no identificando defectos de llene compatibles con tromboembolismo pulmonar. Tronco de la arteria pulmonar 29 mm. (Relación arteria pulmonar / aorta menor de 1). Corazón de tamaño conservado, con adecuada relación de las cámaras cardíacas. Calcificaciones coronarias. Pericardio sin derrame. Moderado derrame pleural derecho y laminar izquierdo, de densidad líquida y sin signos de loculación. Se asocia atelectasia del segmento basal posterior del lóbulo inferior derecho. Vía aérea central principal permeable. Parénquima pulmonar sin focos de condensación ni nódulos mayores de 6 mm. Discretos signos de congestión pulmonar. Aorta torácica de calibre normal, con placas ateromatosas en el arco y aorta descendente. Linfonodos mediastínicos menores de 10 mm. Esqueleto torácico sin lesiones agresivas evidentes.

Impresión diagnóstica:
Sin evidencia de tromboembolismo pulmonar. Derrame pleural bilateral, siendo moderado a derecha. Ateromatosis de vasos coronarios y aórtica. Discretos signos de congestión pulmonar.